Hallazgos:
Árbol traqueo-bronquial principal permeable. Secreciones escasas en bronquio para la lingula. Pulmones adecuadamente insuflados, sin imágenes de condensación ni nódulos sospechosos. Persisten estructuras vasculares tortuosas, en los segmentos lingulares inferior y superior, compatibles con shunt entre circulación pulmonar y sistémica, descritas en examen previo. También se observa dilatación de arteria de la pared torácica hemitórax derecho, sin cambios. Superficies pleurales y pericardio sin alteraciones. Corazón de tamaño normal. Calcificaciones coronarias. Aorta y arteria pulmonar de calibre normal. Dilatación de arterias bronquiales, mayor a derecha. No se observa adenopatías mediastínicas. Esqueleto torácico sin lesiones traumáticas ni infiltrativas evidentes. Alteración del trabeculado óseo T3 y T4, de aspecto no agresivo, sin cambios, posiblemente un hemangiomas. Pequeña hernia hiatal por deslizamiento. Pequeña hernia diafragmática posterior izquierda. Pequeña calcificación en la glándula suprarrenal izquierda, inespecífica.

Impresión:
Shunts arterio-arteriales sistémico-pulmonares sin cambios. Ateromatosis coronaria. Pequeña hernia hiatal.